TC de tórax

Descripción de hallazgos:
Se obtuvo buena representación del territorio lateral pulmonar con la inyección de medio de contraste endovenoso. Tronco de la arteria pulmonar de calibre normal. La relación de diámetro ventrículo izquierdo menor a 1 no se encontró defectos de llene en territorio arterial pulmonar que sugiera la presencia de tromboembolismo. Parénquima pulmonar un atelectasia lineal con dilatación de los bronquios adyacentes en el lóbulo superior derecho, con aspecto de atelectasia cicatricial, asociado a la presencia de linfonodo calcificado a nivel del hilio pulmonar derecho, por lo que impresiona como una secuela granulomatosa. Diminutos nódulos, de diámetro de 2 a 4 mm en segmento basal posterior de lóbulo inferior derecho, y otro de similares características en el segmento basal lateral del lóbulo inferior izquierdo. No observo derrame pleural. No observo neumotórax. La aorta torácica de calibre normal. Corazón de tamaño normal. Los cortes que incluyen abdomen muestran una lesión con aspecto quístico de lóbulo caudado del hígado.

Impresión:
Sin evidencias de tromboembolismo pulmonar actual. Secuela pulmonar parenquimatosa en lóbulo superior derecho. Diminutos nódulos en lóbulos inferiores, más probablemente de naturaleza benigna.